Informe de TC de tórax

Hallazgos:
Árbol traqueo-bronquial principal permeable. No se observa imágenes de condensación ni nódulos. Finas bandas atelectásicas basales posteriores izquierdas, del lóbulo medio y segmento posterior del LSD. No se observa derrame pleural. Corazón de tamaño normal. Pericardio sin alteraciones. Grandes vasos mediastínicos de calibre y trayecto conservados. No se observa linfonodos mediastínicos aumentados de tamaño. No se identifican lesiones óseas traumáticas ni infiltrativas evidentes. Esófago torácico levemente dilatado, con contenido en su interior.

Impresión:
Sin hallazgos patológicos significativos, salvo discreta distensión del esófago